Antecedentes:
Estudio de accesos vasculares.

Hallazgos:
Aterosclerosis aórtica y de arterias ilíacas. Leve dilatación de aorta infrarrenal de 3 cm de longitud con un diámetro máximo de 29 mm, parcialmente trombosado. La medidas de la aorta son las siguientes: Suprarrenal: 26 mm. Infrarrenal: 18 mm. Infrarrenal a la altura del aneurisma 19 mm. Ilíaca común derecha: 11 mm. Ilíaca común izquierda. 10 mm. Femoral derecha: 9 mm. Femoral izquierda: 10 mm. Troncos abdominales permeables y de calibre conservado. Hígado sin lesiones. Vía biliar de calibre normal. Páncreas, bazo y glándulas suprarrenales normales. Riñones bien situados, de tamaño normal. Vejiga distendida, sin imágenes patológicas. Próstata aumentada de volumen. Linfonodos retroperitoneales y pelvianos de tamaño normal. En el tubo digestivo no se observan engrosamientos parietales ni dilatación.

Impresión diagnóstica:
Aterosclerosis aórtica. No se observan signos de estenosis. Aneurisma de aorta infrarrenal.